Hallazgos: Atelectasia cicatricial en el lóbulo superior izquierdo asociado a bronquiectasias cilíndricas varicosas y una de ellas quística. Cambios cicatriciales y atelectasia en el segmento superior del lóbulo inferior izquierdo. Bronquiectasias cilíndricas en segmentos basales de lóbulo inferior izquierdo con impactación mucosa de la vía aérea a distal. Leve hiperinsuflación compensatoria del pulmón derecho. Granulomas calcificados en el lóbulo superior derecho. No se observan nódulos sospechosos. No se observa derrame pleural. Grandes vasos de trayecto y calibre conservado. Corazón de tamaño normal. Pericardio sin alteraciones. Linfonodos hiliares y mediastínicos normales. Hernia hiatal por deslizamiento.
Impresión diagnóstica: Secuelas de tuberculosis. Atelectasia cicatricial en el lóbulo superior izquierdo y bronquiectasias. Bronquiectasias en el lóbulo inferior izquierdo. Granulomas calcificados bilaterales. Hernia hiatal por deslizamiento.